TC de tórax

Descripción de hallazgos:
Comprometiendo la porción lateral y parte de la porción posterior del octavo arco costal derecho, se identifica una lesión osteolítica de aproximadamente 10 - 11 cm de longitud, con zonas de destrucción de la cortical especialmente en el borde superior y medial de la costilla, que se asocia múltiples calcificaciones de morfología nodular y masa de partes blandas que se proyecta hacia nivel subpleural y en menor medida intercostal. No identifico otras lesiones óseas. Placas ateromatosas en cayado aórtico y en territorio v en territorio coronario. Corazón de tamaño normal. No identifico derrame pericárdico. No se observa derrame pleural. Tráquea y bronquios fuentes permeables. Múltiples nódulos pulmonares (al menos 15), todos ellos de pequeño tamaño, presentes en ambos campos pulmonares, el de mayor tamaño en el lóbulo inferior izquierdo, de aproximadamente 6 mm.

Impresión:
Lesión predominantemente osteolítica, de aspecto agresivo, en 8° arco costal derecho. Por su aspecto el primer diagnóstico diferencial es el de un condrosarcoma. Múltiples nódulos pulmonares bilaterales, los que podrían corresponder a localizaciones secundarias.